HALLAZGOS:
Contraste adecuado de la arteria pulmonar y sus ramas, no se identifica defectos de llene sugerentes de trombos. Tronco arterial pulmonar de calibre normal. Corazón de tamaño normal, no se observa derrame pericárdico. Aorta torácica permeable y de calibre conservado. No se observa derrame pleural ni adenopatías. Vía aérea principal permeable. No se observa focos de condensación ni nódulos pulmonares de carácter sospechoso. Sin lesiones óseas de carácter agresivo.